Descripción de hallazgos: Se obtiene contraste adecuado de la arteria pulmonar. No se observa defectos de llene sugerentes de trombo. Tronco de la arteria pulmonar de calibre normal. Camaras cardiacas de tamaño normal. Relacion VD/VI menor a 1. No se observa focos de condensación. Árbol tráqueo-bronquial principal permeable. Grandes vasos mediastínicos de trayecto y calibre normal. No se observa derrame pleural. No se observa linfonodos mediastínicos aumentados de tamaño.
Impresión diagnóstica: Examen negativo para tromboembolismo pulmonar.